TC de tórax

Hallazgos:
Árbol traqueo-bronquial principal permeable. Masa cavitada del segmento basal lateral izquierdo, de pared gruesa e irregular, que mide 54 x 48 x 53 mm de los ejes anteroposterior, transverso y cefalocaudal respectivamente, que interrumpe bronquios subsegmentarios para los segmentos basal lateral y anteromedial. Se asocia a engrosamiento de la pleura parietal izquierda que contacta y nódulos pleurales hacia el segmento basal posterior, y como a leve derrame pleural. Nódulo sólido ovalado de 13 mm se observan en el segmento basal anteromedial izquierda (imagen 122). Lesiones de aspecto secuelar de ambos lóbulos superiores y segmento superior del lóbulo inferior izquierdo, con atelectasias subsegmentarias y bronquiectasias por tracción, que determina importante disminución de volumen. Algunos nódulos centrolobulillares en relación a la lesión secuelar del segmento superior del lóbulo inferior izquierdo. Pericardio fino. Corazón de tamaño normal. Grandes vasos mediastínicos de trayecto y calibre normales. No se observan linfonodos mediastínicos aumentados de tamaño. Pequeña adenopatía hiliar izquierda de 8 mm. Ascenso de fondo gástrico al mediastino posterior. Lesión hipodensa de 80 x 29 mm que rodea el aspecto anterior del cartilago costal de la quinta y sexta costilla izquierda, sin evidente destrucción ósea. Incidentalmente se observa alteración de la diferenciación corticomedular del tercio medio del riñón izquierdo, parcialmente evaluable.

Impresión diagnóstica:
Masa cavitada en el lóbulo inferior izquierdo, asociado a engrosamiento irregular de la pleura parietal adyacente y leve derrame pleural, que impresiona de origen neoplásico. Nódulo en el segmento basal anteromedial izquierdo y pequeña adenopatía hiliar izquierda, que puede der de origen secundario. Lesiones de aspecto secuelar de ambos lóbulos superiores y segmento superior del lóbulo inferior izquierdo, con disminución del volumen pulmonar. Lesión hipodensa en la parrilla costal anterior izquierda, que puede corresponder a lesión secundaria. Hernia hiatal.